Descripción de hallazgos:
Examen técnicamente adecuado, con buena opacificación de la arteria pulmonar y sus ramas. Defectos de llene compatibles con trombos de aspecto agudo de las ramas arteriales pulmonares para los segmentos basales y superior del LID, medial del lóbulo medio, segmentos apical, anterior y posterior del LSD, además de segmentos lingulares y ramas subsegmentarias del lóbulo medio y LII. Áreas de opacidad en vidrio esmerilado en segmentos basales posteriores de los lóbulos inferiores y língula, asociado a focos de relleno alveolar. Bandas atelectásicas en LSD y lóbulo medio. Extenso enfisema pulmonar paraseptal y centroacinar. Tronco de la arteria pulmonar de 26 mm de diámetro. Corazón de tamaño normal, con relación VD/VI menor de 1. Derrame pericárdico severo, con densidad cercana al agua. Aorta de calibre normal, con placas calcificadas marginales ateromatosas. Vasos supraaórticos sin alteraciones significativas. Derrame pleural bilateral leve a izquierda y moderado a derecha, asociado a atelectasias bibasales. No se observan linfonodos mediastínicos aumentados de tamaño. Árbol traqueo-bronquial principal permeable. Esqueleto torácico sin lesiones traumáticas ni infiltrativas evidentes.

Impresión:
Tromboembolismo pulmonar agudo bilateral sin signos de sobrecarga ventricular derecha. Focos de condensación y vidrio esmerilado bibasales que pueden corresponder a infartos - hemorragias pulmonares. Derrame pericárdico severo. Derrame pleural bilateral de mayor cuantía a derecha. Enfisema pulmonar. Ateromatosis aórtica.